Informe de TC de tórax
Hallazgos: Aorta torácica de trayecto y calibre conservado. La aorta ascendente mide hasta 31 mm y la descendente hasta 26 mm. Placas de ateroma en el cayado y la aorta descendente. Tronco de arteria pulmonar de calibre conservado. Corazón de tamaño normal. No se observan adenopatías mediastínicas o hiliares. Tráquea y bronquios permeables. Signos enfermedad pulmonar intersticial caracterizado por opacidades lineales irregulares periféricas, aumento atenuación en vidrio esmerilado en esta misma zonas, algunas bronquiolectasias por tracción y escasa panalización. estas alteraciones tienen predominio basal. No se observan focos de condensación, nódulos sospechosos o signos de atrapamiento aéreo. Superficies pleurales normales, sin derrame. .
Impresión: Aterosclerosis aórtica. Examen sin evidencias de dilatación aorta de la aorta torácica. Signos de enfermedad pulmonar intersticial con patrón de posible UIP.